TC de tórax

Descripción de hallazgos:
Tráquea y bronquios principales permeables. Pulmones bien insuflados, sin imágenes de consolidación ni nódulos sospechosos, pequeñas opacidades subpleurales en ambos lóbulos inferiores, compatibles con ganglios intrapulmonares, mediastino libre, sin adenopatías, corazón y grandes vasos de calibre y trayecto normal. Ganglios de menos de 10 mm en la región supra aórtica y ambas axilas. No se demostró lesiones óseas. Pericardio fino sin derrame. No observo derrame pleural.

Impresión:
Sin hallazgos significativos.